TOMOGRAFÍA COMPUTADA DE TÓRAX

HALLAZGOS:
Árbol traqueobronquial principal permeable. Impactación mucosa bronquial segmentaria y distal de predominio en lóbulos inferiores, asociada a opacidades en árbol en brote. No observo nódulos o masas pulmonares. Derrame pleural izquierdo de leve cuantía, sin realce de la hojas pleurales. No se demostró colecciones intratorácicas. Corazón y grandes vasos del mediastino de calibre y trayecto normal, no hay adenopatías mediastínicas ni hiliares. Reservorio subcutáneo en pared torácica superior derecha, con extremo de catéter en vena cava superior. no se demostró lesiones óseas destructivas en el esqueleto torácico.

IMPRESIÓN DIAGNÓSTICA:
Imágenes de impactación mucosa bronquial y en la vía aérea pequeña, por su distribución plantean fenómenos aspirativos. Leve derrame pleural izquierdo.